Tomografía computada de tórax
Hallazgos: Vía aérea principal permeable. Engrosamiento leve difuso de las paredes bronquiales. Han disminuido significativamente los nódulos centrolobulillares descritos en examen previo, aún persisten en el pulmón derecho y se han resuelto los pequeños focos de condensación bilaterales. Atelectasias subsegmentarias bibasales, mayores a izquierda. No se observa derrame pleural. Grandes vasos mediastínicos permeables y de calibre conservado. Catéter central periférico izquierdo con extremo distal insinuado en aurícula derecha. Corazón de tamaño normal. No se observa derrame pericárdico. Tampoco se observan linfonodos mayores de 10 mm. Sin lesiones óseas de carácter agresivo.
Impresión diagnóstica: Resolución de los focos de condensación bilaterales y significativa disminución de los nódulos centrolobulillares. Resto del examen sin hallazgos significativos.